Descripción de hallazgos: Tráquea y bronquios principales permeables. Algunas bronquiectasias cilíndricas bilaterales. No se observan focos de condensación en el parénquima pulmonar. Múltiples nódulos pulmonares parcialmente calcificados bilaterales, la mayoría de amplia base pleural, los de mayor tamaño miden 23 mm parahiliar izquierda, 22 y 16 mm en el lóbulo inferior izquierdo (imágenes 217 y 223) y 16 mm en lóbulo inferior derecho (imagen 247). Leve enfisema centro lobulillar. Tenues opacidades en vidrio esmerilado en lóbulo medio y ambos lóbulos inferiores. Pleura y pericardio sin alteraciones. Corazón de tamaño normal. Grandes vasos mediastínicos de calibre y trayecto normales. Leve ateromatosis de aorta y coronarias. No se observan linfonodos mediastínicos ni hiliares mayores a 10 mm. No se observa lesiones óseas destructivas.
Impresión diagnóstica: Nódulos pulmonares bilaterales parcialmente calcificados, probablemente residuales, se sugiere controlar. Áreas de opacidad en vidrio esmerilado en lóbulo medio y ambos lóbulos inferiores, posiblemente de origen inflamatorio - infeccioso. Leve ateromatosis aortocoronaria. Leve enfisema pulmonar.